Tomografía computada de tórax

Hallazgos:
Árbol tráqueo-bronquial principal permeable. Bronquiectasias cilíndricas asociadas a nódulos centrolobulillares, con morfología en árbol en brote en ambos campos pulmonares, de predominio derecho, con mayor distribución en los segmentos apical y posterior del LSD, segmento lateral del lóbulo medio, segmento apical del LID, segmento superior lingular y segmento superior del LII. Se observa una bronquiectasia quística aislada en el segmento lingular inferior. Bandas densas de aspecto fibrótico apical derecha. No se observa derrame pleural ni neumotórax. Nódulos sólidos bibasales menores de 3mm, inespecíficos, estables con respecto a examen previo. No se observa linfonodos mediastínicos aumentados de tamaño. Grandes vasos mediastínicos de trayecto y calibre normal. Aorta torácica de calibre y trayecto conservados en todos sus segmentos. La aorta ascendente mide 22 mm y el tronco de la arteria pulmonar 17 mm. Leve prominencia de las arterias bronquiales, menores a 2 mm. Ateromatosis cálcica aórtica del arco aórtico. Cámaras cardiacas de tamaño normal, sin desviación de septo y con relación VD/VI menor a 1. No se observa derrame pericárdico. Clips quirúrgicos en mama derecha. Esqueleto óseo torácico sin lesiones significativas. Pequeñas lesiones quísticas renales bilaterales, la mayor de 8 mm en el riñón izquierdo, de aspecto simple.

Impresión:
Bronquiectasias cilíndricas e imágenes de impactación mucosa de vía aérea periférica. Nódulos pulmonares estables, inespecíficos. Ateromatosis cálcica aórtica. Cambios postquirúrgicos en mama derecha.